TC DE TÓRAX
HALLAZGOS: Árbol traqueo-bronquial principal permeable. No se identifica focos de condensación. Nódulo pulmonar sólido de 2,5 mm en el segmento anterior del LSD, sin cambios (imagen 144), posiblemente impactación mucosa. No han aparecido otros nódulos. Tenue opacidades en vidrio esmerilado en la periferia del lóbulo medio, inespecíficas. Superficies pleurales y pericardio sin alteraciones. Corazón de tamaño normal. Grandes vasos mediastínicos de trayecto y calibre normales. No se observa linfonodos mediastínicos aumentados de tamaño. Esqueleto torácico sin lesiones traumáticas ni infiltrativas evidentes.
IMPRESIÓN: Pequeño nódulo pulmonar del LSD, sin cambios.